Tomografía computada de tórax
Descripción de hallazgos: Examen técnicamente adecuado con buena representación de arterias pulmonares y sus ramas. No se observan defectos de llene compatibles con trombos. El tronco de la arteria pulmonar mide 23 mm. Cámaras cardíacas de tamaño conservado, en relación VD / VI menor a 1. Grandes vasos mediastínicos sin alteraciones. Catéter de quimioterapia subclavio izquierdo, con extremo distal en vena innominada izquierda. No hay signos de trombosis. Superficies pleural y pericárdicas sin alteraciones. Árbol traqueo bronquial principal permeable. Pulmones sin imágenes de condensación. No se observan linfonodos mediastínicos aumentados de tamaño. Esqueleto torácico sin lesiones, Hígado de forma, tamaño conservado, presenta una lesión hipodensa de 51 mm, en segmento VI, con realce periférico. Vía biliar intra y extrahepática fina. En relación a cuerpo del páncreas se observa una imagen seudoquística de 81 mm de diámetro mayor, con clips quirurigicos en su pared.
Impresión: Examen sin evidencias de tromboembolia pulmonar. Lesión focal hepática de aspecto neoplásica. Imagen compatible con pseudoquíste en cuerpo pancreático.